Hallazgos:
Tubo traqueal bien posicionado. Tráquea y bronquios fuentes permeables. Falta de representación algunos bronquios basal derechos, pudiera ser por ocupación por secreciones. Pulmones poco insuflados. Leve ascenso del hemidiafragma derecho. Imagen de condensación atelectasia del lóbulo inferior izquierdo y de segmentos basales del lóbulo inferior derecho. Calcificación en el espesor de la condensación basal izquierda de 4 mm. Además se aprecian otras bandas atelectásicas bilaterales, mayores en lóbulo medio. Pequeños nódulos subpleurales de hasta 5 mm en lóbulo medio, inespecíficos. No se identifican adenopatías mediastínicas. Grandes vasos mediastínicos de calibre conservado. Finas placas calcificadas en aorta torácica. Corazón de tamaño normal. Algunas calcificaciones en vasos coronarios. Pericardio fino, sin derrame. No se observa derrame pleural significativo. Esqueleto torácico sin lesiones agresivas evidentes. Secuelas de fractura de arco costales derechos. Sonda enteral avanzada al abdomen. Catéter venoso central yugular derecho, con extremo distal en vena cava superior.

Impresión:
Imagen de condensación atelectasia en ambos lóbulos inferiores. Ascenso del hemidiafragma derecho. Nódulos subpleurales derechos inespecíficos. Ateromatosis aortocoronaria.